TC DE TÓRAX

HALLAZGOS:
Examen técnicamente adecuado, con buena opacificación de la arteria pulmonar y sus ramas. Defectos de llene compatibles con trombos de aspecto agudo en arterias subsegmentarias basales a derecha y a izquierda. Tronco de la arteria pulmonar de 27 mm de diámetro. Cámaras cardiacas de tamaño conservado, con relación VD/VI < 1. Grandes vasos mediastínicos sin alteraciones. Adenopatía paratraqueal derecha inferior de hasta 10 mm. Superficies pleurales y pericardio sin alteraciones. Árbol traqueo-bronquial principal permeable. Múltiples pequeños focos en vidrio esmerilado redondeados ubicados en todos los lóbulos pulmonares. Bandas parenquimatosas en ambos lóbulos inferiores. Esqueleto torácico sin lesiones. Leves cambios degenerativos en columna dorsal. Incidentalmente se identifica disminución difusa de la densidad del parénquima hepático compatibles con esteatosis.

IMPRESIÓN:
Tromboembolismo pulmonar de aspecto agudo en ramas subsegmentarias basales izquierdas y derechas. Hallazgos descritos son altamente sugerentes de neumonía por covid-19. Adenopatía mediastínica reactiva. Esteatosis hepática.